Informe de TC de tórax

Hallazgos:
Árbol traqueo-bronquial principal permeable. En el segmento anterior del lóbulo medio, dos áreas de vidrio esmerilado, que pueden tener un origen inflamatorio-infeccioso. Pulmones adecuadamente insuflados, sin imágenes de condensación. Nódulo sólido de 5 mm en el segmento superior del LID (imagen 74). Superficies pleurales y pericardio sin alteraciones. Linfonodo pleural adyacente a segmento apical del LSD. Corazón de tamaño normal. Grandes vasos mediastínicos de trayecto y calibre normales. No se observan linfonodos mediastínicos aumentados de tamaño. Linfonodo axilar izquierdo calcificado. Esqueleto torácico sin lesiones traumáticas ni infiltrativas evidentes. Reservorio de quimioterapia en pared torácica anterior derecha con extremo distal insinuado en aurícula derecha.

Impresión diagnóstica:
Áreas de vidrio esmerilado en segmento anterior del lóbulo medio. Pudiese corresponder a compromiso inflamatorio-infeccioso. Nódulo sólido de 5 mm en segmento superior del LSD, inespecífico.